TC de tórax
Hallazgos: Tráquea y bronquios centrales permeables. Nódulo de 9 mm en la región central del segmento anterior del lóbulo superior izquierdo y otros de 2 a 3 mm en el lóbulo superior derecho y lóbulo medio. Otro nódulo de 9 mm en segmento anterior del LSD adyacente y contactando la arteria. Adenopatías de 10 mm cada una en la región paratraqueal inferior izquierda y aorto pulmonar. Corazón y vasos mediastínicos de calibre y trayecto normal. Ateromatosis aórtica. No hay derrame pleural ni pericárdico.
Impresión: Nódulos pulmonares que pueden corresponder a implantes secundarios. Adenopatias mediastínicas. Ateromatosis aórtica.